Informe de TC de tórax

Descripción de hallazgos:
Al patrón reticular y septal presente en examen previo se han sumado extensas áreas de atenuación en vidrio esmerilado en ambos pulmones. No se observan focos de condensación. No se observa derrame pleural. El árbol traqueo bronquial principal se observa permeable. No observo linfonodos mediastínicos aumentados de tamaño. El tronco de la arteria pulmonar se observa de calibre en el límite normal superior (2.9 cm).

Impresión diagnóstica:
Enfermedad pulmonar difusa. La aparición del vidrio esmerilado extenso, es un hallazgo inespecífico. Considerando el antecedente de vasculitis, esto puede corresponder a hemorragia alveolar. Los diagnósticos diferenciales a considerar incluyen enfermedad infecciosa versus fase acelerada de una enfemedad pulmonar intersticial de base.